TC DE TÓRAX
ANTECEDENTES: Granulomatosis con poliangeítis. Tos.
DESCRIPCIÓN DE HALLAZGOS: Tráquea y bronquios permeables. No se observan signos inflamatorios bronquiales. Parénquima pulmonar sin focos de condensación o nódulos. Superficies pleurales normales. Arco aórtico a derecha con arteria subclavia izquierda aberrante. La aorta ascendente mide 28 mm, el cayado aórtico hasta 29 mm. La aorta descendente proximal mide 32 mm y descendente distal 21 mm. El nacimiento de la arteria subclavia izquierda mide 20 mm. Placas de ateroma en el cayado y algunas de la aorta descendente. Arteria pulmonar de calibre normal. Corazón de tamaño normal. No se observan signos inflamatorios de las paredes vasculares aórticas o de los troncos supraaórticos. Linfonodos mediastínicos e hiliares de tamaño normal. Aumento de tamaño del lóbulo tiroideo derecho con tenues imágenes nodulares. Estructura ósea sin lesiones destructivas o infiltrativas.
IMPRESIÓN: Examen sin hallazgos sugerentes de recidiva de su enfermedad. Arco aórtico a derecha con arteria subclavia izquierda aberrante.